Tomografía computada de tórax

Descripción de hallazgos:
Reservorio de quimioterapia en pared torácica superior izquierda, con su extremo distal en vena cava superior. Árbol tráqueo-bronquial principal permeable. Grandes vasos mediastínicos de trayecto y calibre normal. Pulmones bien insuflados, sin evidencias de condensación. Dos nódulos de 3 mm en el segmento apicoposterior del lóbulo superior del pulmón izquierdo, sin cambios significativos en comparación a examen previo. Opacidades lineales parenquimatosas de aspecto atelectásico en lóbulo medio. No se observa derrame pleural. No se observa linfonodos mediastínicos aumentados de tamaño. Corazón de tamaño normal.

Impresión:
Nódulos pulmonares izquierdos, de naturaleza indeterminada sin variación significativa en comparación a examen previa.